Hallazgos:
Vía aérea principal permeable. No se observa focos de condensación. Pequeño nódulo de 3 mm en el segmento anterior del lóbulo superior derecho y nódulos de 6 mm en los segmentos basal anterior y basal posterior del lóbulo inferior derecho, sincambios. No han aparecido otros nódulos. Grandes vasos mediastínicos permeables y de calibre normal. El tronco arterial pulmonar es de calibre normal, mide 26 mm Corazón de tamaño normal, sin derrame pericárdico. Calcificaciones en arterias coronarias. No se observa adenopatías mediastínicas ni hiliares. No se observa derrame pleural. Compromiso difuso óseo, con lesiones osteolíticas y otras imágenes insuflativas en arcos costales, algunas con signos de fracturas antiguas.

Impresión:
Nódulos pulmonares derechos estables. Compromiso óseo difuso, concordante con antecedente de mieloma. Ateromatosis coronaria.